TOMOGRAFÍA COMPUTADA DE TÓRAX

DESCRIPCIÓN DE HALLAZGOS:
Árbol traqueobronquial principal permeable. En el lóbulo inferior derecho persisten nódulo alargado correspondiente a lesión endobronquial, confluente, cuyo tamaño total alcanza aproximadamente 20 mm, lo que representa estabilidad con respecto a estudio precedente. El resto de los pequeños nódulos pulmonares, algunos de ellos calcificados permanecen estables. Pulmones adecuadamente insuflados, mínimo enfisema centrolobulillar en lóbulos superiores. Corazón y grandes vasos mediastínicos de calibre y trayecto normal, calcificación severa de la aorta y coronarias. No hay adenopatías mediastínicas. No se demostró lesiones óseas destructivas.

IMPRESIÓN:
Implante endobronquial del lóbulo inferior derecho, que permanecen estable en tamaño. Pequeños nódulos pulmonares sin variación significativa. Acentuada ateromatosis cálcica aortocoronaria.